Informe de TC de tórax

Descripción de hallazgos:
Adenopatias supraclaviculares derechas y cervicales inferiores. Conglomerado de adenopatías mediastínicas confluentes que se extiende desde el grupo subcarinal hasta los grupos mediastinicos superiores incluyendo el espacio prevascular y retrotraqueal. Comprime y desplaza la vena cava superior, cayado de la ácigos y ambos troncos venosos braquiocefálicos , los que se observan permeables. Invade parcialmente la vena pulmonar superior derecha. Se extiende hacia el hilio derecho, ocluyendo completamente el bronquio del lóbulo medio, con atelectasia parcial de este lóbulo. Engloba y comprime la arteria interlobar y sus ramas, ocluyendo parcialmene la arteria segmentaria medial del LM. Dilatación de la vena yugular externa derecha Aumento de grosor del intersticio axial y periférico en el pulmón derecho. Discreto aumento de grosor del intersticio axial en el pulmon izquierdo. Nódulo mixto de 20 mm en el segmento superior del lóbulo inferior derecho, con centro solido de 10 mm . Enfisema paraseptal y centrolobulillar moderado. No se observa derrame pleural ni pericárdico. Corazón de tamaño normal. Aorta y tronco de la arteria pulmonar permeables y de calibre conservado. Ateromatosis aórtica. No se identifican lesiones óseas. Tiroides aumentada de tamaño de forma difusa. Nódulo tiroideo derecho.

Impresión:
Conglomerado adenopatico mediastinico con compromiso de estructuras vasculares y bronquiales descritos. Aumento de grosor intersticial pulmonar, que puede ser secundario a linfangitis carcinomatosa o a bloqueo linfático. Nódulo pulmonar de aspecto neoplásico en el lóbulo inferior derecho (no necesariamente el responsable del extenso compromiso mediastinico). Enfisema pulmonar. Ateromatosis aórtica.